TC de tórax
Hallazgos: Árbol traqueo-bronquial principal permeable. Masa pulmonar de bordes espiculados en lóbulo medio, que ocluye bronquio del segmento lateral, de similar morfología y tamaño, mide actualmente de 15 x 36 mm en plano axial. Persiste atelectasia del lóbulo medio. No han aparecido nuevos nódulos pulmonares ni focos de condensación. Enfisema centrolobulillar moderado y paraseptal leve, sin cambios respecto al estudio previo. Superficies pleurales y pericardica sin alteraciones. Corazón de tamaño normal, sin derrame pericárdico. Grandes vasos mediastínicos permeables y de calibre conservado. Placas ateromatosas hipodensas en aorta descendente. Vena yugular interna izquierda de menor calibre, sin variación No se observan linfonodos hiliares y mediastínicos mayores de 10 mm. No se observan lesiones óseas destructivas en el esqueleto torácico
Impresión: Masa pulmonar derecha, estable en tamaño y morfología. El resto del estudio no presenta cambios.